Informe de TC de tórax

Hallazgos:
Vía aérea principal permeable. Pulmones bien insuflados, sin áreas de condensación. Nódulos pulmonares bilaterales estables en tamaño desde el año 2013, el mayor de 5 mm adyacente a la cisura menor. No han aparecido nuevos nódulos. Ya no se observa la zona de vidrio esmerilado en el aspecto medial del segmento basal posterior de LID que estaba presente en examen de Mayo del 2015. Atelectasia subsegmentaria lingular. Corazón de tamaño normal. Calcificaciones en pared aortica. Calcificaciones en arterias coronarias. Grandes vasos mediastínicos de calibre y trayectos normales. El tronco de la arteria pulmonar mide 25 mm y la aorta ascendente mide 32 mm. No se observa adenopatías hiliares ni mediastínicas. Superficies pleurales y pericárdicas sin alteraciones. No se observa alteraciones destructivas de esqueleto torácico.

Impresión:
Resolución de opacidad focal en vidrio esmerilado en lóbulo inferior derecho, lo que sugiere naturaleza inflamatoria. Nódulos pulmonares estables respecto a exámenes previos.